TC de tórax
Hallazgos: Se obtiene un adecuado contraste de la arteria pulmonar y sus ramas. El tronco de la arteria pulmonar se observa de calibre normal ( 2.4 cm ). Se observan defectos endoluminales compatibles con trombo en la rama izquierda de la arteria pulmonar, extendiéndose hacia ramas segmentarias del lobulo superior e inferior. También se observa trombo a nivel de la arteria interlobar derecha, con extensión hacia las ramas de los segmentos basales del lóbulo inferior derecho. Cámaras cardiacas de tamaño normal. Relación VD/VI menor de 1. Pulmones bien insuflados. Se observa un engrosamiento nodular de aspecto inespecifico en la plano de la cisura oblicua mayor a izquierda. No se observa derrame pleural.
Impresión: TEP agudo en los segmentos descritos.